HALLAZGOS:
Árbol traqueo-bronquial permeable. Masa en el lóbulo inferior derecho, que compromete principalmente los segmentos basales lateral y anterior, mide aproximadamente 51 x 46 mm en sus diámetros mayores, de contorno lobulado, parcialmente delimitado, sólida pero predominantemente hipodensa por áreas de densidad líquida, de aspecto necrótico. Pequeña calcificación en su interior. La lesión contacta la pleura de la cisura mayor, desplaza estructuras vasculares adyacentes y determina amputación de los bronquios de los segmentos comprendidos. Engrosamiento de la pared del bronquio intermedio. Atelectasia parcial del lóbulo inferior derecho. No se observa foco de condensación ni otros nódulos pulmonares mayores de 5 mm. Engrosamiento septal liso y del intersticio axial del lóbulo inferior derecho. Grandes vasos mediastínicos de calibre conservado. Arteria subclavia derecha aberrante, como variante anatómica. Corazón de tamaño normal. Derrame pleural laminar derecho. No se observa derrame pericárdico Adenopatías en la región paratraqueal inferior derecha e izquierda, subcarinales, subaórticas e hiliares derechas, estas últimas de hasta 18 mm. Pequeño linfonodos hiliares izquierdos de 9 mm. Compromiso osteolítico del cuerpo vertebral y elementos laterales izquierdos de la vértebra T2, de los cuerpos vertebrales T12 y L1 y de los elementos posteriores derechos de T7, con componente de partes blandas, que se extiende al canal raquídeo.

IMPRESIÓN:
Masa pulmonar del lóbulo inferior derecho de aspecto neoplásico. Adenopatías mediastínicas e hiliares bilaterales. Derrame pleural laminar derecho. Compromiso intersticial del lóbulo inferior derecho, que puede corresponder a edema o linfangitis. Lesiones osteolíticas vertebrales dorsales y lumbares, según lo descrito, compatibles con implantes secundarios, con componente de partes blandas que se extiende al canal raquídeo.